Informe de TC de tórax
Descripción de hallazgos: Vía aérea principal permeable. No se observa focos de condensación. Marcado engrosamiento del intersticio axial y periférico, asociado a tenues opacidades en vidrio esmerilado pulmonares bilaterales de predominio central y distribución en parche. Algunas densidades nodulares periféricas parcialmente definidas bilaterales de hasta 4 mm. Dos imágenes quísticas de hasta 6 mm en el lóbulo infeior derecho y pequeñas imágenes cistoideas menores de 3 mm en la superficie anterior del lóbulo superior izquierdo. Derrame pleural laminar bilateral. No se observa neumotórax. Grandes vasos mediastínicos de calibre conservado. Aorta torácica con algunas placas de ateroma hipodensas de superficie irregular en aorta descendente. Aumento de tamaño del ventrículo izquierdo. No se observa derrame pericárdico. Linfonodos mediastínicos de hasta 12 mm en la región subcarinal. Pequeñas imágenes nodulares hipodensas en el lóbulo tiroideo derecho.
Impresión: Hallazgos compatibles con edema pulmonar. Derrame pleural laminar bilateral. Leve dilatación del ventrículo izquierdo. Ateromatosis aórtica.